TC de tórax
Hallazgos: Ha aumentado el derrame pleural izquierdo, que actualmente es de cuantía moderada a severa, determinando atelectasia del lóbulo inferior izquierdo. Persiste engrosamiento nodular pleural, parcialmente valorable dado que no se usó contraste, impresiona de similar cuantía que en el estudio previo. En cuanto al parénquima pulmonar persisten dos pequeñas imágenes nodulares en el campo derecho, no se han agregado nuevos nódulos pulmonares y estos permanecen estables. Hay engrosamiento del intersticio axial y periférico a izquierda, que pudiera presentar fenómeno de reabsorción del derrame o linfangitis carcinomatosa. No observo adenopatías mediastínicas. Grandes vasos mediastínicos de calibre normal. Corazón de tamaño normal. Pericardio sin alteraciones.
Impresión: Control de Ca de mama, aumento del derrame pleural izquierdo. Resto sin variación significativa.